Descripción de hallazgos:
Árbol tráqueo-bronquial principal permeable. Los hallazgos descritos previamente en el parénquima pulmonar no presentan variaciones. Ha aparecido leve derrame pleural a derecha y ha aumentado el derrame pleural izquierdo, el que actualmente hacia su segmento superior presenta morfología biconvexa sugerente de tabicación. Se asocia a atelectasia pasiva parcial del lóbulo inferior izquierdo. No se observan engrosamientos nodulares de la pleura. Corazón y grandes vasos sin cambios. No se observa linfonodos mediastínicos aumentados de tamaño. Lesiones óseas sin variaciones.

Impresión:
Leve derrame pleural bilateral, mayor a izquierda. Resto del estudio sin variaciones.